TC de tórax
Hallazgos: Árbol traqueo-bronquial principal permeable. No se observa imágenes de condensación ni nódulos sospechosos. Superficies pleurales y pericardio sin alteraciones. Corazón de tamaño normal. Grandes vasos mediastínicos de calibre y trayecto conservados. No se observan linfonodos mediastínicos aumentados de tamaño. Leve aumento de tamaño de glándula tiroides, de estructura heterogénea. Esqueleto torácico sin lesiones óseas traumáticas ni infiltrativas.
Impresión: Bocio leve.